Tomografía computada de tórax
Hallazgos: Tráquea y bronquios fuentes permeables, con algunas secreciones en el lumen de la tráquea. Persiste imagen nodular endobronquial en el segmento posterior del lóbulo superior derecho, sin variaciones. Masa pulmonar apical derecha asociada a condensación distal de similar tamaño que en examen previo. Los múltiples nódulos y masas pulmonares bilaterales no han variado significativamente en número ni en tamaño, así como tampoco el compromiso septal nodular. Derrame pleural laminar a derecha y leve a izquierda con imágenes densas pleurales basales izquierdas, compatibles con cambios post pleurodesis. No se observa neumotórax. Grandes vasos mediastínicos de calibre y trayecto conservados. Corazón de tamaño normal. Linfonodos mediastínicos de tamaño conservado. Pequeña hernia hiatal por deslizamiento. Múltiples lesiones escleróticas en el esqueleto torácico, algunas de ellas expansivas en los arcos costales posteriores izquierdos, sin variaciones significativas.
Impresión: Control de neoplasia pulmonar, sin variaciones significativas respecto a estudio previo.